Hallazgos: Vía aérea central permeable. No se observa focos de condensación ni nódulos sospechosos. Retículo subpleural y pericisural en lóbulos inferiores, LM y língula. No se observa bronquiectasias ni panal. Superficies pleurales sin alteraciones. Corazón de tamaño normal. Calcificaciones coronarias. Pericardio fino. Grandes vasos mediastínicos de trayecto y calibre normales. Placas de ateromas mixtas aórticas y en origen de troncos supraaórticos. Destaca placa hipodensa y de bordes irregulares, de aspecto vulnerable en el arco aórtico. No se observa adenopatías mediastínicas. Pequeño nódulo hipodenso tiroideo derecho de 4 mm. No se observa lesiones óseas de aspecto agresivo. Cambios degenerativos multisegmentarios en columna cervical y dorsolumbar. Masa suprarrenal derecha lobulada de 38 x 22 mm. Nódulos suprarrenales izquierdos de 15 y 26 mm. Adelgazamiento cortical renal derecho parcialmente visualizado.
Impresión: Signos de enfermedad pulmonar intersticial difusa con patrón indeterminado para UIP. Ateromatosis aortocoronaria y supraaórtica. Pequeño nódulo tiroideo derecho. Masa suprarrenal derecha. Nódulos suprarrenales izquierdos. Cicatriz renal derecha.